INFORME DE TC DE TÓRAX
ANTECEDENTES: Radiografía de tórax con mayor densidad del intersticio en base derecha.
HALLAZGOS: Árbol traqueo-bronquial principal permeable. Pulmones adecuadamente insuflados, se observa atelectasia lineal en segmento medial del lóbulo medio. No se observan nódulos. Superficies pleurales y pericardio sin alteraciones. Corazón de tamaño normal. Grandes vasos mediastinicos de calibre y trayecto normales. Calcificación parietal en arco aórtico. No se observan linfonodos mediastinicos aumentados de tamaño. Esqueleto torácico sin lesiones traumáticas ni infiltrativas evidentes.
IMPRESIÓN: Atelectasia lineal en el lóbulo medio.